Informe de TC de tórax

Hallazgos:
Árbol tráqueo-bronquial principal permeable. Grandes vasos mediastínicos de trayecto y calibre normal, con escasas placas cálcicas parietales a nivel del arco aórtico. Arteria subclavia derecha aberrante como variante con diámetro proximal del 17 mm. La aorta ascendente mide 35 mm y la descendente 27 mm. El tronco de la pulmonar mide 26 mm. Pulmones bien insuflados, sin imágenes de condensación. Nódulo de 5 mm en el segmento apical del lóbulo superior derecho. No se observa derrame pleural. No se observa linfonodos mediastínicos aumentados de tamaño. Corazón de tamaño normal.

Impresión diagnóstica:
Aterosclerosis aórtica leve. Pequeño nódulo pulmonar derecho de naturaleza indeterminada.